Tomografía computada de tórax
Descripción de hallazgos: Aorta torácica de calibre y trayecto conservado en todos sus segmentos evaluados. Placa de ateroma calcificada en arteria subclavia izquierda. En fase portal se hace evidente la presencia de un spot hiperecogénico adyacente al aspecto anterior del quinto arco costal posterior derecho, hallazgo sugerente de un foco de sangrado activo, posiblemente en relación a la vasculatura intercostal. Tronco de la arteria pulmonar de 27 mm de diámetro. No se observan defectos de llene en el árbol arterial pulmonar compatibles con trombos. Restantes grandes vasos mediastínicos de trayecto y calibre conservados. Corazón de tamaño normal. Calcificaciones en arterias coronarias. Tubo traqueal a 58 mm de la carina. Tráquea y bronquios principales derecho e izquierdo permeables. Secreciones en bronquio fuente derecho. Cambios postquirúrgicos de segmentectomía apical superior derecha, con elementos de sutura y tubo de drenaje pleural con extremo distal en región apical derecha. Imágenes de condensación en los segmentos residuales del lóbulo superior derecho de predominio peribronquial, con aparente pequeña cavitación en el segmento anterior del lóbulo superior derecho. Regresión parcial de las opacidades nodulares y en vidrio esmerilado del campo pulmonar izquierdo. Atelectasias del lóbulo inferior izquierdo y de los segmentos posterior y lateral del lóbulo inferior derecho. Neumotórax laminar y leve enfisema de las partes blandas de la pared torácica derecha Aumento del moderado derrame pleural bilateral, el cual en control actual impresiona de significativa mayor cuantía a derecha. Tenue aumento de densidad del tejido adiposo mediastínico, posiblemente por cambios edematosos en contexto postquirúrgico. Catéteres venosos yugulares bilaterales, con extremos distales en vena cava superior. El resto del estudio sin nuevos hallazgos relevantes que consignar.
Impresión: Hallazgos sugerentes de foco de sangrado activo en relación al aspecto anterior del quinto arco intercostal posterior derecho, posiblemente en relación a la vasculatura intercostal. Cambios postquirúrgicos de segmentectomía apical del lóbulo superior derecho. Persisten focos de condensación y pequeña cavitación en los segmentos residuales del lóbulo superior derecho. Regresión parcial la opacidades nodulares y en vidrio esmerilado perihiliares del campo pulmonar izquierdo. Atelectasia del lóbulo inferior izquierdo y parcial del lóbulo inferior derecho. Neumotórax laminar derecho. Moderado derrame pleural bilateral, de significativa mayor cuantía a derecha con respecto a estudio previo.